Tomografía computada de tórax

Hallazgos:
Vía aérea principal permeable. No se observa focos de condensación ni nódulos pulmonares sospechosos. Superficie pleural lisa, sin derrame. Grandes vasos mediastínicos de calibre conservado. Extensas calcificaciones parietales aórticas, en el origen de los troncos supraaórticos y las arterias coronarias. Corazón de tamaño normal, no se observa derrame pericárdico. Linfonodos mediastínicos e hiliares de tamaño normal. Esqueleto torácico sin lesiones infiltrativas. Hemangioma del cuerpo vertebral L1.

Impresión:
Ateromatosis aortocoronaria.